Tomografía computada de tórax
Hallazgos: Árbol traqueo-bronquial principal permeable. Engrosamiento bronquial difuso y pequeñas opacidades nodulares periféricas en lóbulo medio y língula, que pueden corresponder a focos de impactación mucosa. No se identifican imágenes de condensación. Pequeños nódulos pulmonares sólidos en segmento superior del lóbulo inferior derecho de 5 mm y otros en língula de hasta 3 mm. Opacidades lineales bibasales en segmentos posteriores, de aspecto atelectásico. Grandes vasos mediastínicos de calibre y trayecto conservados. Algunas placas ateromatosas parcialmente calcificadas en aorta y en vasos supraaórticos. Pericardio sin alteraciones.. No se observa derrame pleural. Corazón de tamaño normal. Calcificaciones en el plano del anillo mitral. No se identifican linfonodos mediastínicos aumentado de tamaño. Esqueleto torácico sin lesiones de aspecto infiltrativo evidentes. Cambios degenerativos en columna dorsal. Glándula tiroides aumentada de tamaño, con nódulos tiroideos hipodensos bilaterales, mayores a derecha donde miden hasta 15 mm.
Impresión diagnóstica: Pequeños nódulos pulmonares, indeterminados. Ateromatosis aórtica y de vasos supraaórticos. Calcificación del anillo mitral. Bocio multinodular.